Informe de TC de tórax

Descripción de hallazgos:
Examen técnicamente de adecuado, con adecuada opacificación de la arteria pulmonar y sus ramas. No se observan defectos de llenado en la circulación pulmonar compatibles con trombos. Tronco de la arteria pulmonar de 22 mm de diámetro. Cámaras cardíacas de tamaño conservado, con relación VD/VI < 1. Aorta y vena cava superior de calibre normal. Escasa ateromatosis aórtica. Catéter venoso yugular derecho con extremo distal en vena cava superior. Árbol traqueo-bronquial principal permeable. Focos de condensación parcheados en todos los lóbulos pulmonares, de predominio periférico, asociados a opacidades en vidrio esmerilado y densidades lineales perilobulillares, algunas de ellas con morfología en "arcadas". No se observa derrame pleural. Pericardio sin alteraciones. No se observan linfonodos mediastínicos aumentado de variado. Esqueleto torácico sin lesiones de aspecto agresivo. Cambios degenerativos en la columna dorsal. Litiasis cálcica en la vesícula biliar. Sonda enteral avanzada hacia el duodeno.

Impresión diagnóstica:
Examen sin evidencias de tromboembolismo pulmonar. Hallazgos altamente sugerentes de neumonía por COVID-19, con algunos signos organización. Colecistolitiasis. Ateromatosis aórtica.